Tomografía computada de tórax

Hallazgos:
Vía aérea principal permeable. No se observan focos de condensación ni nódulos sospechosos. Superficies pleurales y pericardio sin alteraciones. Corazón de tamaño normal. Grandes vasos mediastínicos de calibre normal. Defecto de llenado no oclusivo en la periferia de la vena yugular interna derecha. No se observan adenopatías mediastínicas. Tampoco hay evidencia lesiones óseas de aspecto agresivo.

Impresión:
Sin evidencia diseminación torácica. Trombo adherido a la pared de la vena yugular interna derecha.